TC de tórax

Hallazgos:
Vía aérea principal permeable. Engrosamiento leve de paredes bronquiales central. No se observa focos de condensación ni nódulos de carácter sospechoso. Algunas impactaciones mucosas en la vía aérea distal de los lóbulos superiores. Mínimos cambios fibróticos subpleurales en lóbulo medio y lóbulo inferior derecho. No se identifica derrame pleural. Grandes vasos mediastínicos permeables y de calibre conservado. Placas de ateroma no calcificadas en aorta descendente. Corazón de tamaño normal, no se observa derrame pericárdico. Linfonodos mediastínicos de tamaño normal. Algunos linfonodos hiliares derechos, inespecíficos. Extenso compromiso osteoblástico del esqueleto torácico.

Impresión diagnóstica:
Compromiso osteoblástico difuso compatible con diseminación de enfermedad de base. Ateromatosis aórtica.